Descripción de hallazgos:
Al comparar con examen de Mayo del 2010, uno de los nódulos ubicados en el segmento apicoposterior izquierdo no se observa. Otro nódulo ubicado en el segmento lingular superior es tenuemente visible y el resto de los nódulos izquierdos, de mayor tamaño, no presentan variaciones. Estos últimos también estaban presentes en el examen del año 2008 y no presentan cambios. A derecha se visualiza sólo una opacidad nodular en el lóbulo medio que

Impresión diagnóstica:
No han aparecido nuevos nódulos. Superficies pleurales normales. Grandes vasos de configuración y calibre conservado. Ateromatosis aórtica y de arterias coronarias. Corazón de tamaño normal. No se observa linfonodos hiliares o mediastínicos aumentados de tamaño.